TC de tórax
Descripción de hallazgos: Tráquea y bronquios principales permeables. Estructuras vasculares mediastínicas de trayecto y calibre normal. Placa cálcica en el arco aórtico. No se observa linfonodos mediastínicos aumentados de tamaño. Cámaras cardíacas de tamaño normal. Escasas calcificaciones en arterias coronarias. Pericardio fino. No se observa derrame pleural. Densidades reticulares intra lobulillares en ambos pulmones, de distribución cortical sin una evidente gradiente craneocaudal. En lóbulos inferiores presenta algunas imágenes de bronquiolectasias por tracción. No se observa panal. Pequeña bula en el LII. Nódulo sólido periférico de 5 mm de diámetro en el segmento apical del lóbulo sural derecho (imagen 33). Deformidad en cuña de la vértebra lumbar L1 por aplastamiento de su plataforma superior.
Impresión: Enfermedad pulmonar difusa cortical con escasos elementos de fibrosis. Patrón de posible UIP. Pequeño nódulo pulmonar sólido de naturaleza determinada en el LSD. Ateromatosis cálcica aórtica y coronaria leve.